Hallazgos: Examen con artefacto de movimiento y adquisición en espiración, lo que dificulta la interpretación. Aorta torácica y troncos supraaórticos permeables, sin hematomas murales ni flap de disección. No se observa lesiones traumáticas agudas en los grandes vasos del mediastino. Tronco de la arteria pulmonar de 26 mm de diámetro. Cámaras cardiacas de tamaño conservado. No se observa derrame pericárdico. Árbol traqueobronquial principal permeable. A nivel pectoral izquierdo se observa solución de continuidad irregular de las partes blandas, que se extiende hacia planos profundos, con laceración pulmonar a nivel del segmento apicoposterior del LSI de aproximadamente 6 cm, que contacta en las estructuras broncovasculares de dicho segmento, sin comprometerlas. Arteria y vena subclavias izquierdas permeables. Neumotórax y derrame pleural izquierdo leves. Dudoso neumotórax laminar derecho. Neumomediastino leve y enfisema de partes blandas cervical inferior y pectoral izquierdo, en relación a la solución de continuidad antes descrita. Fractura del segundo arco costal anterior izquierdo, con pequeño fragmento óseo de 6 mm en desplazado hacia las partes blandas de la región pectoral. No se observa focos de condensación ni nódulos sospechosos. No se observa linfonodos mediastínicos aumentados de tamaño.
Impresión diagnóstica: Solución de continuidad de partes blandas pectoral izquierda, concordante con antecedente clínico, asociada a laceración pulmonar del lóbulo superior izquierdo, neumomediastino leve, hidroneumotórax izquierdo leve y fractura del segundo arco costal anterior izquierdo, según lo descrito. Sin evidencias de lesión vascular torácica.